Tomografía computada de tórax

Descripción de hallazgos:
Traquea y bronquios principales permeables, de calibre conservado. Densidad reticular intralobulillar periférica, con distribución cefalocaudal creciente, asociado a bronquielectasias por tracción y panalización en las bases. Nódulos pulmonares calcificados bilaterales. Nódulos cisural derecho no calcificado de 6 mm. Nódulo subpleural izquierdo de 13 mm. Nódulo subpleural de 6 mm en el lóbulo medio. Grandes vasos mediastínicos de calibre conservado. La arteria pulmonar mide 26 mm, la aorta ascendente 34 mm y la descendente 24mm. Calcificaciones parietales aorticas y de arterias coronarias. Corazón de tamaño normal. Pleura y pericardio sin alteraciones. No se observan linfonodos mediastínicos, hiliares ni parietales aumentados de tamaño. Estructura ósea sin hallazgos significativos.

Impresión:
Signos de enfermedad pulmonar difusa, con caracteristicas de UIP. Nódulos pulmonares de naturaleza indeterminada. Ateromatosis aortica y coronaria.